Tomografía computada de tórax
Descripción de hallazgos: Árbol traqueo-bronquial principal permeable. Extenso compromiso pulmonar bilateral tanto periférico como peribroncovascular, caracterizado por vidrio esmerilado y condensación, el vidrio esmerilado predomina en regiones anteriores y superiores y las condensaciones hacia posterior y en las bases. Nódulos pulmonares sólidos ovalados (2) de 5 y 4 mm en el segmento apical del lóbulo superior derecho, de base pleural, que impresionan corresponder a linfonodos intrapulmonares. No se identifican nódulos sospechosos. Superficies pleurales y pericardio sin alteraciones. Corazón de tamaño normal. Grandes vasos mediastínicos de trayecto y calibre normales. Adenopatía paratraqueal inferior derecha de 11 mm. Esqueleto torácico sin lesiones de aspecto agresivo. Material de osteosíntesis en cabeza humeral derecha.
Impresión: Compromiso parenquimatoso pulmonar bilateral multifocal altamente sugerentes de neumopatía COVID 19. Adenopatía mediastínica, inespecífica.